Tomografía computada de tórax

Hallazgos:
Tráquea y bronquios principales permeables. Bronquiectasias quísticas y varicosas bilaterales, predominantes en ambos lóbulos inferiores, lóbulo superior derecho y língula. Se asocia a numerosas imágenes de impactación mucosa, con algunos niveles hidroaéreos y focos de condensación lobulillar. Derrame pleural derecho de leve cuantía, con engrosamiento de las hojas pleurales. Placa calcificada en la pleura diafragmática derecha y otras pequeñas en ambas bases. Pericardio sin alteraciones. Corazón de tamaño normal. Calcificación leve del anillo mitral. Vasos mediastínicos de calibre y trayecto normales. Ateromatosis aorto coronaria y de vasos supra aórticos. Adenopatías paratraqueales e hiliar a derecha y subcarinal, miden hasta 14 mm. Esqueleto torácico sin lesiones destructivas ni infiltrativas. Múltiples discopatías degenerativas dorsales.

Impresión:
Bronquiectasias bilaterales con signos de sobreinfección. Leve derrame pleural derecho. Calcificaciones pleurales bilaterales ¿exposición a Asbesto? Adenopatías mediastínicas e hiliares probablemente en contexto inflamatorio-infeccioso. Ateromatosis aorto coronaria y de vasos supraórticos.